Descripción de hallazgos:
Tráquea y bronquios permeable. Aumento del diámetro traqueal anteroposterior. Secreciones traqueales asociadas. Leve engrosamiento de las paredes bronquiales bilateral. Enfisema centrolobulillar y paraseptal de distribucion predominante en lobulos superiores. No se identifican nodulos pulmonares sospechosos mayores de 5 mm. Granulomas calcificados de 2 mm subpleurales en segmento posterior de lóbulo superior derecho, superior del lóbulo inferior derecho y língula. cavidad pleural sin evidencia de derrame. Corazón de tamaño normal. Arteria pulmonar de calibre normal. Aorta de calibre y trayecto normales, con placas de ateroma calcificadas en las paredes. No se identifican adenopatías mediastínicas ni axilares. Pared torácica sin lesiones. No se identifican lesiones óseas.Leves cambios degenerativo de columna dorsal. Lesión hipodensa cortical renal derecha de 12 mm.

Impresión diagnóstica:
Moderado enfisema pulmonar de predominio en ambos lóbulos superiores. Leve engrosamiento intersticial bronquial bilateral probablemente inflamatorio. Leve ateromatosis aórtica. Nodulo cortical renal derecho hipodenso.